TC DE TÓRAX

HALLAZGOS:
Tráquea y bronquios principales permeables, se ve oclusión completa del bronquio interlobar derecho y signos de broncograma mucoso en lóbulo medio e inferior derechos. La colección hidroaérea con aspecto de absceso pulmonar del lóbulo inferior derecho ha aumentado su tamaño, presenta menor cantidad de gas que en el estudio previo, su diámetro alcanza aproximadamente 8 cm y se encuentra en aparente continuidad con la colección pleural ipsi lateral. La colección pleural derecha presenta menor cantidad de gas que en estudios previos, el cual se encuentra en situación no dependiente, lo que sugiere un contenido más bien organizado, las paredes de esta colección realzan en forma importante. Hay dos drenajes pleurales derechos, ambos con su extremo distal dirigido hacia el vértice pulmonar, no en relación a la colección descrita. Leve derrame pleural izquierdo. En cuanto al compromiso parenquimatoso pulmonar, persisten opacidades irregulares de relleno alveolar en segmento anterior de lóbulo superior izquierdo y lóbulo inferior izquierdo, se han hecho más evidentes engrosamientos de los septos interlobulillares en el campo pulmonar derecho. La aorta y la arteria pulmonar se ven permeables y de calibre normal. Hay múltiples adenopatías mediastínicas en ubicación paratraqueal superior, inferior y subcarinales, que no han variado significativamente. Corazón de tamaño normal. Leve derrame pericárdico. Esófago torácico de características conservadas. En los cortes que incluyen abdomen llama la atención importante engrosamiento de las paredes del estómago.

IMPRESIÓN:
Oclusión del bronquio intermediario derecho, con fenómenos post obstructivos en lóbulo medio e inferior derechos. Absceso del lóbulo inferior derecho, de mayor tamaño que en estudios previos. Empiema derecho, con dos drenajes pleurales que no impresionan dirigidos hacia la cavidad principal. Derrame pleural izquierdo sin signos tomográficos de complicación. Importante edema de las paredes gástricas.